Tomografía computada de tórax
Hallazgos: Árbol tráqueo-bronquial principal permeable. No se observan imágenes de condensación ni nódulos sospechosos. Bandas parenquimatosas pulmonares retráctiles en lóbulos superiores y lóbulo medio, sin cambios. Se han resuelto las opacidades en vidrio esmerilado de los lóbulos inferiores, descritas en estudio previo. Superficies pleurales y pericardio sin alteraciones. No se observa derrame pleural. Disminución de calibre de las venas yugular interna y subclavia izquierdas, sin cambios. El resto de los grandes vasos mediastínicos son de trayecto y calibre normal. Ateromatosis cálcica de la aorta, vasos supraaórticos y coronarios. Corazón de tamaño normal. Linfonodos prominentes de los grupos paraaórtico, subaórtico y paratraqueal superior derecho, sin cambios de tamaño respecto a estudio previo. No se observan linfonodos mediastínicos ni hiliares mayores de 10 mm. Tejido con densidad de partes blandas mal delimitado de la pared torácica anterior, asociado a retracción dermo-epidérmica a este nivel y lesiones líticas en el tercio inferior del esternón, sin cambios. Fractura por aplastamiento del cuerpo vertebral de T11 y T12, sin lesiones de partes blandas asociado y con respecto del muro posterior. Mastectomía bilateral. Pequeña hernia hiatal.
Impresión: Control de cáncer de mama, con compromiso óseo y de partes blandas de la pared torácica anterior, posiblemente secundario a radioterapia, sin cambios. Cambios post actínicos pulmonares en lóbulos superiores y lóbulo medio, sin cambios. Ateromatosis aortocoronaria.